Hallazgos: Tráquea y árbol bronquial principal permeables. Resolución del engrosamiento parietal de los bronquios fuente, lobares y segmentarios. Bronquiectasias cilíndricas y atelectasia parcial del lóbulo medio. Bronquiectasias quísticas en segmento lingular inferior. No se observa nódulos de carácter sospechoso ni focos de condensación. Persisten sin variación significativa los engrosamientos pleuroparenquimatosos posteriores en los lóbulos superiores y lóbulo medio. Patrón de atenuación en mosaico pulmonar bilateral, con áreas de atrapamiento aéreo en lóbulo medio y língula. No se observa derrame pleural ni pericárdico. Corazón de tamaño normal. Calcificaciones coronarias. Grandes vasos mediastínicos de trayecto conservado. Leve dilatación del tronco de la arteria pulmonar, mide 31 mm, sin cambios. Ateromatosis cálcica del arco aórtico. Linfonodos de tamaño conservado, algunos calcificados. No se observan lesiones óseas de aspecto agresivo. Persiste el aumento de tamaño difuso de la tiroides.
Impresión: Resolución del engrosamiento parietal bronquial bilateral. Bronquiectasias y signos de bronquiolitis constrictiva en lóbulo medio y língula. Engrosamientos pleuro-parenquimatosos de lóbulos superiores y medio, compatibles con fibroelastosis pleuropulmonar, sin cambios. Ateromatosis aortocoronaria. Bocio difuso. Leve dilatación de la arteria pulmonar.